TOMOGRAFÍA COMPUTADA DE TÓRAX

DESCRIPCIÓN DE HALLAZGOS:
Árbol traqueo-bronquial principal permeable. Ha desaparecido la condensación y atelectasia del LII, visualizándose atelectasia subsegmentaria-cicatriz residual. Nódulo de 3 mm ubicado en segmento lateral del LII. (IM95/SE2), en retrospectiva ya visible en TC de enero 2014 y sin cambios. Superficies pleurales y pericardio sin alteraciones. Corazón de tamaño normal. Grandes vasos mediastínicos de trayecto y calibre normales. El tronco de la arteria pulmonar mide 24 mm, la raíz de la Aorta mide 31 mm. No se observan linfonodos mediastínicos aumentados de tamaño. Esqueleto torácico sin lesiones.

IMPRESIÓN:
Nódulo pulmonar de aspecto indeterminado, estable.